Tomografía computada de tórax
Hallazgos: La aorta ascendente, arco aórtico, aorta descendente torácica y los segmentos visibles de la aorta ascendente abdominal son de calibre normal, con escasas placas ateromatosas calcificadas que no determina estenosis significativa, sin imágenes sugerentes de disección, ni formaciones aneurismáticas. Escasas placas ateromatosas calcificadas en el origen de los vasos supraaórticos. Válvula aórtica tricúspide, con una anillo parcialmente calcificado que mide 25 x 26 x 24 mm con discretas calcificaciones en sus de sus caderas. Tronco de la arteria pulmonar de 27 mm de diámetro. Cámaras cardiacas de tamaño conservado, con relación VD/VI < 1. Linfonodos mediastínicos de tamaño normal. Superficies pleurales y pericardio sin alteraciones. Árbol traqueo-bronquial principal permeable. Pulmones adecuadamente insuflados, sin imágenes de condensación ni nódulos. Escasas bandas atelectásicas subsegmentarias basales derechas. Esqueleto torácico sin lesiones. En los segmentos abdominales visibles se identifican lesiones quísticas de aspecto simple de mayor número y tamaño en estudio previo. Además se aprecia dilatación de la vía biliar extrahepática, también presente estudio previo.
Impresión: Examen sin evidencia de síndrome aórtico agudo. Escasa enfermedad ateromatosa cálcica aórtica y de vasos supraaórticos. Valvulopatía aórtica calcificada. Quistes hepáticos de aspecto simple, de mayor número y tamaño que en estudio previo. Dilatación de la vía biliar extrahepática sin factor evidente en los segmentos visualizados ya presente en estudio previo.